TC DE TÓRAX
ANTECEDENTES CLÍNICOS: Neoplasia de colon en estudio. Metástasis suprarrenales y adenopatías retroperitoneales.
DESCRIPCIÓN DE HALLAZGOS: Tráquea y bronquios permeables. Enfisema pulmonar centrolobulillar moderado. No se identifican focos de condensación. Nódulo ovalado y bien delimitado en el lóbulo inferior derecho de 8 mm (imagen 196). Nódulo subpleural adyacente a la superficie diafragmática derecha con una pequeña calcificación central, benigno. Derrame pleural marginal derecho. Aorta torácica y arteria pulmonar de calibre conservado. Placas de ateroma en la pared aórtica. Corazón de tamaño normal. Linfonodos hiliares y mediastínicos sin alteraciones. Linfonodo cervical inferior izquierdo de leve mayor tamaño que lo habitual. Estructura ósea sin lesiones destructivas o infiltrativas.
IMPRESIÓN: Nódulo pulmonar derecho inespecífico. Mínimo derrame pleural derecho. Enfisema pulmonar moderado.